HALLAZGOS: Árbol tráqueo-bronquial principal permeable. Grandes vasos mediastínicos de trayecto y calibre normales. Pequeñas placas ateromatosas calcificadas. Pulmones sin imágenes de condensación ni nódulos mayores a 4 mm. No se observa derrame pleural. No se observa linfonodos mediastínicos aumentados de tamaño. Corazón de tamaño normal. Calcificaciones valvulares aórticas. Esqueleto torácico sin lesiones destructivas.
IMPRESIÓN: Ateromatosis aórtica.